TC de tórax

Hallazgos:
Vía aérea principal permeable. No se observan imágenes de condensación, nódulos de más de 4 mm, ni derrame pleural. Superficies pleurales y pericárdica sin alteraciones. Corazón de tamaño normal. Grandes vasos mediastínicos de calibre y trayecto normal. El tronco de la arteria pulmonar mide 29 mm y la aorta ascendente mide 35 mm No se observan linfonodos mediastínicos aumentados de tamaño. Esqueleto torácico sin lesiones destructivas.

Impresión:
Examen sin hallazgos sugerentes de diseminación en el tórax.